Informe de TC de tórax
Hallazgos: Artefacto de movimiento. Vía aérea principal permeable. Tubo endotraqueal a 27 mm. de la carina. Condensación y atelectasia parcial de los lóbulos inferiores. Leve derrame pleural bilateral. No se observa neumotórax. Grandes vasos mediastínicos de calibre normal, con algunas placas de ateroma calcificadas parietales aórticas. Corazón aumentado de tamaño. Calcificaciones en arterias coronarias. Linfonodos mediastínicos de tamaño normal. Sonda enteral con extremo infradiafragmático. Catéter venoso yugular derecho con extremo en vena cava superior. Hígado disminuido de tamaño, de contornos nodulares. Aumento de tamaño del bazo. Estructuras vasculares dilatadas y tortuosas en la región del hilio esplénico. Leve cantidad de líquido peritoneal perihepático y periesplénico.
Impresión diagnóstica: Condensación y atelectasia parcial de los lóbulos inferiores. Leve derrame pleural bilateral. Cardiomegalia. Ateromatosis cálcica aórtica y de arterias coronarias. Signos de daño hepático crónico asociado a hipertensión portal.